Tomografía computada de tórax
Antecedentes: TVP ilíaca externa derecha de reciente diagnóstico.
Hallazgos: Adecuado contraste de la arteria pulmonar y sus ramas. No se observa defectos de llene sugerentes de trombos. Tronco arterial pulmonar de calibre normal. Corazón de tamaño conservado, no se observa derrame pericárdico. Aorta torácica de calibre normal, con escasas placas de ateroma parietales parcialmente calcificadas. Arteria subclavia derecha aberrante, como variante anatómica. No se observa adenopatías. No se identifica derrame pleural. Vía aérea principal permeable. No se observa focos de condensación ni nódulos pulmonares sospechosos. Esqueleto torácico sin lesiones infiltrativas. Cambios de aspecto secuelar traumático en arcos costales anteriores bilaterales.
Impresión: Sin evidencias de tromboembolismo pulmonar. Ateromatosis aórtica.